TOMOGRAFÍA COMPUTADA DE TÓRAX

DESCRIPCIÓN DE HALLAZGOS:
Árbol traqueo-bronquial principal permeable. Tenues opacidades basales derechas en vidrio esmerilado sugerentes de algún grado de congestión pulmonar. Extenso derrame pleural izquierdo, con algunas burbujas de gas en su interior y compromiso atelectásico de todo el pulmón izquierdo, presentan dos porciones loculadas apicales izquierdas de 45 y 85 mm. respectivamente.En el parénquima pulmonar basal se observa burbujas de gas de disposición irregular, asociado a parènquima de menor densidad adyacente. Densidades lineales basales derechas, de aspecto atelectásico. Corazón aumentado de tamaño con calcificaciones parietales de arterias coronarias. Leve derrame pericardico. Tronco pulmonar dilatado, mide hasta 33 mm. de diámetro. Extensas placas calcicas parietales en aorta y vasos supra aórticos. Adenopatias mediastínicas para aórticas izquierdas, para traqueales, subcarinales e hiliares de hasta 18 mm. de diámetro menor. Sonda enteral avanzada hacia estomago.

IMPRESIÓN:
Extenso derrame pleural izquierdo con dos loculaciones apicales y atelectasia completa del pulmón ipsilateral. Las burbujas de gas descritas podrían corresponder a condensación asociado a necrosis-fistula.Considerar lesión neoplásica complicada. Adenopatias mediastínicas e hiliares bilaterales. Cardiomegalia y leve derrame pericardico. Aumento de calibre del tronco pulmonar. Extensas ateromatosis calcica aórtica, de vasos supra aórticos y arterias coronarias.